TC de tórax
Descripción de hallazgos: Árbol traqueo bronquial principal permeable. No se observan imágenes de condensación. Pequeño nódulo pulmonar calcificado en segmento anterior del lóbulo superior izquierdo, sin variaciones. No se observa derrame pleural ni neumotórax. Grandes vasos mediastínicos de calibre normal. Linfonodos mediastínicos de tamaño normal. Corazón de tamaño normal. No se observa derrame pericárdico.
Impresión: Examen sin evidencias de diseminación intratorácica de enfermedad de base.